TC de tórax

Descripción de hallazgos:
Árbol traqueo-bronquial principal permeable. No se identifican imágenes de condensación ni nódulos. En los segmentos apical y anterior de lóbulo superior derecho ha aparecido retículo, bronquiectasias y algunas bandas atelectásicas, lo más probable en el contexto post radioterapia. Superficies pleurales y pericardio sin alteraciones. Corazón de tamaño normal. Grandes vasos mediastínicos de calibre y trayecto conservados. Placas ateromatosas calcificadas del arco aórtico, del origen de los vasos supraaórticos y de la aorta descendente. No se identifican linfonodos mediastínicos aumentados de tamaño. Esqueleto torácico sin lesiones óseas traumáticas ni destructivas evidentes. Espondilosis dorsal multisegmentaria asociado a nódulos de Schmörl. Se identifica parcialmente fracturada conminuta impactada humeral derecha. Cambios postquirúrgicos en la mama derecha. Calcificaciones mamarias bilaterales, sin cambios. Reservorio de quimioterapia yugular que el nuevo con extremo distal en vena cava superior.

Impresión:
Examen sin evidencias de metástasis al tórax de primario conocido. Cambios post radioterapia pulmonar derecho. Ateromatosis aórtica.